Informe de TC de tórax

Descripción de hallazgos:
Tráquea y bronquios principales permeables. Pulmones poco insuflados con extensos fenómenos de atelectasia pasiva en lóbulos inferiores. No se reconoce un foco de condensación, ni infarto pulmonares. Corazón y grandes vasos mediastino sin alteraciones tomográficas. No observo derrame pericárdico. Derrame pleural bilateral de leve cuantía sin realce de las hojas pleurales.

Impresión:
Derrame pleural bilateral, fenómenos de atelectasia pasiva en ambas bases pulmonares.